INFORME DE TC DE TÓRAX

HALLAZGOS:
Examen técnicamente adecuado, con buena opacificación de la arteria pulmonar y sus ramas. Defectos de llenado parcial en las ramas para los segmentos posterior y apical del LSD y en ramas para los segmentos basales del LID, compatibles con trombos. Tronco de la arteria pulmonar de 25 mm de diámetro. Cámaras cardiacas de tamaño conservado, con relación VD/VI < 1. No se observa derrame pericárdico. Placas de ateroma parcialmente calcificadas del arco aórtico. No se observan linfonodos mediastínicos aumentados de tamaño. Linfonodos calcificados hiliares derechos. No se identifica derrame pleural ni neumotórax. Placa pleural calcificada de 15 mm en el segmento superior del LID. Árbol traqueo-bronquial principal permeable. Múltiples focos de opacidades en vidrio esmerilado y focos de condensación, periféricos y peribroncovasculares, de predominio basal y algo mayores a derecha. Esqueleto torácico sin lesiones traumáticas ni infiltrativas evidentes. Aumento difuso leve de tamaño de la glándula tiroides.

IMPRESIÓN:
Tromboembolismo pulmonar agudo en ramas segmentarias del pulmón derecho, sin signos de sobrecarga ventricular derecha. Hallazgos tomográficos compatibles con neumonía viral, considerar COVID-19. Ateromatosis aórtica. Bocio leve.